Hallazgos: Árbol tráqueo-bronquial principal permeable. Grandes vasos del mediastino de trayecto y calibre normales. La aorta ascendente mide 30 mm y la descendente 28 mm. El tronco de la arteria pulmonar principal mide 26 mm Lobectomía media. Varios nódulos pulmonares en el parénquima pulmonar de ambos hemitórax, sin cambios al comparar con previos No hay derrame pleural. No se observa linfonodos mediastínicos aumentados de tamaño. Corazón de tamaño normal. Segmentos visibles de abdomen muestran esteatosis hepática.
Impresión: Control de nódulos pulmonares, sin variaciones significativas respecto a estudios previos.